TC de tórax

Hallazgos:
Vía aérea principal permeable. No se observa focos de condensación. Atelectasias en banda bibasales. No se identifica nódulos de carácter sospechoso ni derrame pleural. Grandes vasos mediastínicos de calibre conservado. Calcificaciones parietales aórticas. Corazón de tamaño normal, no se observa derrame pericárdico. Pequeña hernia hiatal por deslizamiento. No se observa adenopatías. Pequeños nódulos hipodensos tiroideos bilaterales. Esqueleto torácico sin lesiones destructivas. Cambios degenerativos en la columna dorsal.

Impresión:
Sin evidencias de diseminación secundaria. Nódulos tiroideos. Ateromatosis aórtica. Hernia hiatal.